Descripción de hallazgos:
Árbol tráqueo-bronquial principal permeable. Grandes vasos mediastínicos de trayecto y calibre normal. Pulmones bien insuflados. Nodulos pulmonares en los siguientes segmentos (no presentan variación con respecto a examen previo). LOBULO SEGMENTO MM TIPO LSD posterior 4 solido LM medial 3 solido LM lateral 4 Solido LID basal medial 3 solido Nódulo de 10 mm endoluminal en bronquio subsegmentario anterior del LSI, que lo dilata y se extiende hacia distal. No presenta variación con respecto a examen previo. Escasas imágenes de enfisema centrolubilillar. No se observa derrame pleural. No se observa linfonodos mediastínicos aumentados de tamaño. Corazón de tamaño normal. En cortes abdominales altos destancan quistes renales derechos, fosa renal izquierda ausente.

Impresión:
Nodulos pulmonares de caracter indeterminado. El nódulo endoluminal del LSI puede corresponder a una metastasis endobronquial.